TC DE TÓRAX
HALLAZGOS: Árbol tráqueo-bronquial principal permeable. Opacidades nodulares confluentes marginadas por tenues opacidades en vidrio esmerilado en el segmento basal posterior del LID. No se observa derrame pleural. En este estudio no angiográfico se observan defectos de llene compatibles con trombo en rama lobar para el lóbulo medio y ramas segmentarias basales inferiores derechas. Corazón de tamaño normal. Pericardio sin alteraciones. No se observa desviación del septo interventricular, con relación VD/VI menor a 1. Grandes vasos mediastínicos de trayecto y calibre normales. defecto de lleno periférico, alargado en tronco venoso braquiocefálico, sugerente de trombosis antigua. No se observan linfonodos mediastínicos aumentados de tamaño. Esqueleto torácico sin evidencias de lesión ósea destructiva. Catéter reservorio de quimioterapia subcutáneo subclavio izquierdo con su extremo distal en la vena cava superior.
IMPRESIÓN DIAGNÓSTICA: Tromboembolismo pulmonar de rama lobar para el lóbulo medio y ramas segmentarias basales inferiores derechas, sin signos de sobrecarga del ventrículo derecho. Opacidades nodulares basales derechas marginadas por tenues opacidades en vidrio esmerilado posiblemente de origen inflamatorio-infeccioso.